Tomografía computada de tórax
Hallazgos: Tráquea y bronquios principales permeables, de calibre conservado. Engrosamiento bronquial y leve dilatación cilíndrica en el lóbulo superior derecho y lóbulos medio con impactación mucosa algunas opacidades nodulares periféricas con morfología de árbol en brote. Disminución del volumen del segmento lingular inferior. Nódulo sólido de 4 mm en la periferia del segmento basal lateral del LID. Varios nódulos pulmonares calcificados, de hasta 3 mm, de aspecto benigno, en ambos campos pulmonares. Líneas basales bilaterales de aspecto atelectásico. Grandes vasos mediastínicos de calibre conservado. La arteria pulmonar mide 26 mm, la aorta ascendente 33 mm y la descendente 26 mm. Calcificaciones parietales aórticas. Corazón de tamaño normal. Leve engrosamiento y calcificación pleural basal izquierda de aspecto residual. Linfonodos mediastínicos aumentados de tamaño, hasta 11 mm en ventana aortopulmonar. Linfonodos axilares, infraclaviculares y cervicales inferiores aumentados de tamaño en forma bilateral, hasta 14 mm a derecha. Estructura ósea sin alteraciones significativas.
Impresión diagnóstica: Bronquiectasias cilíndricas derechas leves. Los pequeños nódulos descritos pueden corresponder a impactación mucosa de la vía aérea distal o leve bronquiolitis infecciosa. Adenopatías mediastínicas, cervicales inferiores, infraclaviculares y axilares. Nódulos pulmonares de aspecto benigno y uno de naturaleza indeterminada. Ateromatosis aórtica.